TOMOGRAFÍA COMPUTADA DE TÓRAX

HALLAZGOS:
Examen presenta artefacto metálico por prótesis humeral izquierda. Arbol tráqueo-bronquial principal permeable. No se observan imágenes de condensación, derrame pleural ni neumotórax. No se observan nódulos pulmonares de aspecto sospechoso. Pleura fina. Grandes vasos mediastínicos de calibre y trayecto normal. La aorta ascendente mide 27 mm y el tronco de la arteria pulmonar mide 24 mm. No se observan linfonodos mediastínicos aumentados de tamaño. No se observan lesiones óseas destructivas en el esqueleto torácico.

IMPRESIÓN:
Examen sin evidencias de diseminación intratorácica.